TC de tórax

Hallazgos:
Árbol traqueobronquial principal permeable. No se identifica foco de condensación. Pequeño nódulo de 2 mm en segmento apical de lóbulo superior derecho (imagen 61), sin cambios. Otra pequeña imagen nodular de 2 mm descrita en el mismo segmento impresiona corresponder a un cruce vascular. No han aparecido otros nódulos. No se identifica derrame pleural ni pericárdico. Grandes vasos mediastínicos de trayecto y calibre normales. Corazón de tamaño normal. Disminución de tamaño de adenopatías cervicales inferiores izquierdas, retrocrurales, del ligamento pulmonar derecho y paracardíacas a izquierda, p.ej., una adenopatía paracardíaca izquierda disminuyó de 12 a 8 mm. No se aprecia lesiones óseas traumáticas ni destructivas torácicas. Reservorio de quimioterapia en hemitórax izquierdo, con extremo distal de catéter en vena innominada.

Impresión:
Disminución de tamaño de adenopatías mediastínicas y cervicales. Pequeño nódulo del lóbulo superior derecho, estable.